Descripción de hallazgos:
Adecuada opacificación de arteria pulmonar y de sus ramas, no se visualiza defecto de llene intraluminales sugerentes de trombos. Arteria pulmonar de calibre conservados. Relación ventrículo derecho/ventrículo izquierdo menor a 1. Árbol tráqueo-bronquial principal permeable. Grandes vasos mediastínicos de trayecto y calibre normal. Ateromatosis calcica con trombosis mural de cayado aortico y aorta descendente Pulmones poco insuflados, enfisema paraseptal de predominio en lóbulos superiores. Fenómenos hipoventilatorios basal derecho. No se observa derrame pleural. Adenopatía hiliar derecha de 18 mm. Corazón de tamaño normal. Cuerpo extraño metálico hepatico. Lesion hipodensa de 23 mm de aspecto quística en segmento VI del hígado.

Impresión:
Examen negativo para TEP. Ateromatosis cálcica de cayado áortico y aorta descendente Enfisema pulmonar. Adenopatía hiliar derecha.